Tomografía computada de tórax

Antecedentes:
Tumor retroperitoneal operado, colectomía, perforación duodenal reintervenida el 10 de octubre. Se compara con examen de 2015.

Hallazgos:
Examen limitado por artefacto de movimiento respiratorio. Vía aérea principal permeable. No se observa focos de condensación. Atelectasias bibasales. Algunas imágenes lineales periféricas en los lóbulos superiores, con leve retracción de la pleura, acompañadas de nódulos pequeños micronódulos de predominio periférico y distribución aleatoria. Derrame pleural izquierdo moderado y laminar derecho. Grandes vasos mediastínicos de calibre conservado. Imagen hipodensa en relación al extremo distal de catéter yugular derecho, en el lumen de la vena cava superior. Corazón de tamaño normal. No se observa derrame pericárdico. No se identifica adenopatías mediastínicas. Esqueleto torácico sin lesiones destructivas.

Impresión:
Líneas subpleurales y nódulos pulmonares bilaterales de predominio en lóbulos superiores, de aspecto residual granulomatoso. Trombosis de aspecto agudo en extremo de catéter central en vena cava superior. Derrame pleural moderado izquierdo y laminar derecho.